Hallazgos: Árbol tráqueo-bronquial principal permeable, con engrosamiento bronquial difuso y signos de impactación mucosa principalmente en el lóbulo inferior derecho. No se observan imágenes de condensación. Persisten de similar tamaño los dos nódulos de hasta 14 mm en el lóbulo superior derecho, uno de ellos asocia a bronquiectasias. Pequeño nódulos centrolobulillares bilaterales, en mayor número que en el estudio previo. Moderado enfisema centrilobulillar y leve enfisema paraseptal, de mayor magnitud. Han aparecido atelectásicas del segmento medial del lóbulo medio y del segmento basal anteromedial del lóbulo inferior izquierdo, asociado a bronquiectasias. Leve derrame pleural bilateral, con signos de organización a derecha, de menor cuantía. Cardiomegalia global. Grandes vasos mediastínicos de trayecto y calibre normales. Ateromatosis cálcica aortocoronaria y de vasos supraaórticos. Adenopatía paratraqueal inferior derecho de 12 mm, sin cambios. Esqueleto torácico sin lesiones de carácter agresivo. Aumento de tamaño tiroideo.
Impresión diagnóstica: Nódulos centrolobulillares bilaterales, en mayor número en el estudio previo, probablemente en contexto de enfermedad pulmonar intersticial asociada al tabaco. Engrosamiento bronquial y fenómenos de impactación mucosa, de probable origen inflamatorio - Infeccioso. Moderado enfisema pulmonar. Atelectasias segmentarias en lóbulo medio y lóbulo inferior izquierdo. Derrame pleural bilateral leve, con signos de organización, de menor cuantía. Ateromatosis cálcica aortocoronaria y de vasos supraaórticos.